TOMOGRAFÍA COMPUTADA DE TÓRAX
DESCRIPCIÓN DE HALLAZGOS: Artefacto de movimiento que limita parcialmente la evaluación de la imagen. El examen presenta correcta opacificación de la arteria pulmonar y sus ramas. No se identifica defectos de llenado en el árbol arterial pulmonar. El tronco de la arteria pulmonar mide 27 mm. Corazón de tamaño normal con relación VD / VI menor a 1. No se observa engrosamiento ni derrame pericárdico. Restante vasos mediastínicos de trayecto y calibre conservados. No se visualiza adenopatías hiliares ni mediastínicas. Árbol traqueo-bronquial principal permeable. No se observa focos de condensación ni nódulos mayores de 5 mm. No se observa engrosamiento ni derrame pleural. Tampoco hay neumotórax. Esqueleto torácico sin evidencia de lesiones óseas traumáticas ni destructivas.
IMPRESIÓN: Examen sin evidencia de tromboembolismo pulmonar.